Tomografía computada de tórax
Hallazgos: Árbol traqueo bronquial permeable. Finas imágenes lineales en lóbulos inferiores, língula y lóbulo medio sin cambios. Calcificaciones gruesas del lóbulo medio, en relacion a broncocele, sin cambios. Las densidades reticulares periféricas del segmento posterior del lóbulo superior derecho con bronquiectasias por tracción y discreto engrosamiento del espacio subpleural no han variado (posiblemente secuelas de neumonitis actinica). Todos los nódulos pulmonares previamente descritos no han variado de tamaño. Ninguno sobrepasa los 9 mm. No han aparecido nuevas lesiones. Ateromatosis cálcica aórtica. No se observan linfonodos mayores a 10 mm en el mediastino. Reservorio de quimioterapia en pared torácica anterior izquierda y catéter venoso subclavio izquierdo, con su extremo en vena cava superior. Corazón de tamaño normal.
Impresión diagnóstica: Pequeños nódulos pulmonares bilaterales de naturaleza indetermina, sin cambios. Ateromatosis cálcica aórtica.